Informe de TC de tórax

Antecedentes clínicos:
Baja de peso en estudio. Observación colangiocarcinoma.

Hallazgos:
Vía aérea central principal permeable. No se identifican focos de condensación. Pequeño nódulo de 3 mm que en el segmento anterior del lóbulo superior derecho (imagen 95) y otros adosados a la cisura izquierda también de hasta 3mm (imágenes 52, 120 y 170). Corazón de tamaño normal. Pericardio fino, sin derrame. No se observa derrame pleural. Grandes vasos mediastínicos de calibre y trayecto conservados. Dos adenopatías epipericárdicas, ubicadas hacia el aspecto anterior del VD, de 12 mm y 8 mm. Resto de los linfonodos mediastínicos de tamaño conservado. Esqueleto torácico sin lesiones agresivas evidentes.

Impresión:
Pequeños nódulos pulmonares, indeterminados. Adenopatías epipericárdicas.